TC de tórax
Descripción de hallazgos: Arbol tráqueo bronquial principal permeable. Septos interlobulillares engrosados en las bases pulmonares. Leve derrame pleural bilateral mayor a derecha. Cardiomegalia . Extensas calcificaciones valvulares aórtica. Aorta ascendente aumentada de calibre mide hasta 46 mm. Leve derrame pericárdico. Arteria pulmonar aumentada de calibre, mide hasta 31 mm. Nódulo calcificado de 6 mm. en el segmento superior del lóbulo inferior derecho, de aspecto benigno, Pequeña placa calcificada en el origen de la arteria subclavia izquierda. Linfonodo paratraqueal inferior derecho de hasta 10 mm.
Impresión: Extensas calcificaciones del plano valvular aórtico. Dilatación aneurismática de aorta ascendente. Leve cardiomegalia y signos sugerentes de edema pulmonar intersticial. Leve derrame pericárdico.